Hallazgos: Traquea y bronquios principales permeables. En el parénquima pulmonar las imágenes de enfermedad intersticial y fibrosis no presentan variaciones significativas. No se observan focos de condensación ni focos de aumento de densidad en vidrio esmerilado destacado. Grandes vasos de configuración y calibre conservado. Catéter de quimioterapia con extremo en vena cava superior. Corazón de tamaño normal. Han disminuido significativamente de tamaño las adenopatías mediastínicas e hiliares izquierdas visualizadas en estudio previo, como ejemplo la adenopatía de mayor tamaño adyacente a la ventana aorto pulmonar y que medía 4 x 2.1 actualmente mide 3.1 x 0.9 cm y una anterior a esta que medía 1.7 cm actualmente mide 10 mm. Linfonodos paratraqueales y subcarinal sin variaciones. Engrosamiento de la glándula suprarrenal izquierda. No se observan lesiones óseas de aspecto de secundario.
Impresión diagnóstica: Ca pulmonar de células grandes en tratamiento. Disminución significativa de las adenopatías hiliares y mediastínicas visualizadas en estudio previo. Signos de enfermedad intersticial y fibrosis pulmonar sin variaciones significativas.